Informe de TC de tórax

Hallazgos:
Árbol traqueo bronquial principal permeable. No se observan imágenes de condensación. Nódulos pulmonares visibles en estudio previo se encuentran de similares características y dimensiones. No han aparecido nuevos nódulos pulmonares. Corazón de tamaño normal. No se observa derrame pericárdico. No se observa derrame pleural ni neumotórax. Grandes vasos mediastínicos de trayecto y calibre normales. Reservorio subcutáneo izquierdo, con su extremo distal en vena cava superior, sin cambios. Linfonodo hiliar derecho de 9 mm, sin cambios significativos. Linfonodo retrocrural derecho de menor tamaño que en estudio previo. Esclerosis del cuerpo vertebral de C7, que no era evidente en estudios previos.

Impresión diagnóstica:
Control de cáncer de colon etapa IV, con nódulos pulmonares bilaterales estables. Esclerosis del cuerpo vertebral de C7 sospechoso un compromiso secundario.